TC de tórax

Descripción de hallazgos:
Árbol tráqueo-bronquial principal permeable. Grandes vasos mediastínicos de trayecto y calibre normal. Pulmones bien insuflados, sin imágenes de condensación ni nódulos. Banda atelectásica subsegmentaria a nivel de la língula. Derrame pleural bilateral mayor a derecha. Bandas atelectasicas del lóbulo inferior derecho. No se observa linfonodos mediastínicos aumentados de tamaño. Corazón de tamaño normal. No se observan alteraciones del esqueleto torácico.

Impresión diagnóstica:
Derrame pleural bilateral. Atelectasias subsegmentarias bilaterales.